TC de tórax

Descripción de hallazgos:
El ensanchamiento mediastínico observado en radiografía es secundario a elongación vascular y lipomatosis. Árbol traqueo-bronquial principal permeable, con leve engrosamiento de las paredes bronquiales Opacidades lineales periféricas y pequeño nódulo aspecto residual a derecha. Opacidad en vidrio esmerilado en el segmento apical lóbulo superior derecho No se observan imágenes de condensación ni nódulos mayores de 4 mm Derrame pleural bilateral, sin engrosamiento superficies pleurales. Pericardio sin alteraciones. Arteria aórtica con dilatación segmentaria en arco aórtico de hasta 38 mm, resto del trayecto sin dilatación. Ateromatosis aorta torácica y abdominal en segmento visible, Calcificación en coronarias. Arteria pulmonar de calibre conservado. Corazón de tamaño aumentado No se observan linfonodos mediastínicos aumentados de tamaño. Bocio tiroideo, no se observan otras masas cervicales Esqueleto torácico con cambios degenerativos, Sin evidencia de lesiones traumáticas ni infiltrativas Lesiones renales bilaterales de aspecto quísticos Aerobilia

Impresión:
Sin evidencia de masas cervicales o mediastínicas. Cardiomegalia. Derrame pleural bilateral leve. Pequeño foco aumento atenuación en vidrio esmerilado en el lóbulo superior derecho, posiblemente inflamatorio. Ateromatosis aórtica y calcificación de coronarias